INFORME DE TC DE TÓRAX

DESCRIPCIÓN DE HALLAZGOS:
Árbol tráqueo-bronquial principal permeable. Grandes vasos mediastínicos de trayecto y calibre normal. Pulmones bien insuflados, sin imágenes de condensación. Nódulo calcificado de 4 mm en el segmento anterior del LSD. No se observa derrame pleural. No se observa linfonodos mediastínicos, hiliares, parietales o axilares aumentados de tamaño. Corazón de tamaño normal. Calcificaciones mamarias bilaterales, de predominio a izquierda. Pequeña hernia hiatal. Lesiones focales hepáticas, que impresionan como quistes simples. Calcificaciones en la emergencia del tronco celiaco y arteria mesentérica superior, sin signos de estenosis significativa.

IMPRESIÓN:
Pequeña hernia hiatal.